TC DE TÓRAX

HALLAZGOS:
Árbol traqueo-bronquial principal permeable. Leve enfisema centrolobulillar y parasepatl sin cambios. No se observan imágenes de condensación ni nódulos sospechosos. Fibrosis posicional del LID, en relación a espondilosis T7-T8, sin cambios. Bandas atelectásicas subsegmentarias basales derechas. Superficies pleurales y pericardio sin alteraciones. Corazón de tamaño normal. Calcificaciones coronarias. Sonda enteral por esófago torácico con extremo distal a nivel abdominal. Grandes vasos mediastínicos de trayecto y calibre normales. Ateromatosis cálcica aórtica y de vasos supra aórticos. No se observan linfonodos mediastínicos aumentados de tamaño. Fracturas costales desplazadas, parcialmente consolidadas del sexto al noveno arcos laterales derechos, previamente no visibles. Persiste calcificación en las partes blandas perihumerales derechas, sin cambios.

IMPRESIÓN:
Mínimo enfisema pulmonar. Ateromatosis aorto-coronaria y de vasos supra aórticos. Fracturas costales derechas.